Tomografía computada de tórax
Hallazgos: Árbol tráqueo-bronquial principal permeable. Grandes vasos mediastínicos de trayecto y calibre normal. La aorta ascendente mide 31 mm de diámetro, la descendente mide 22 mm. El tronco de la arteria pulmonar es de 22 mm. Pulmones bien insuflados, sin imágenes de condensación. Nódulo subpleural paracisural en segmento anterior del LSD, de 5mm. Nódulo calcificado en lóbulo superior derecho de 2 mm. Nódulo calcificado de 2 mm en segmento superior del lóbulo inferior izquierdo. No se observa derrame pleural. No se observa linfonodos mediastínicos aumentados de tamaño. Corazón de tamaño normal. Pericardio sin alteraciones. Espondilosis torácica.
Impresión diagnóstica: Nódulo indeterminado de 5 mm en LSD. Múltiples nódulos calcificados. Espondilosis torácica.